INFORME DE TC DE TÓRAX

HALLAZGOS:
Vía aérea principal permeable. No se observa imágenes de condensación. Opacidad parenquimatosa focal periférica en el lóbulo superior izquierdo, inespecífica, sin cambios. Algunas imágenes quísticas pulmonares bilaterales de hasta 6 mm, de pared fina, sin cambios. No se observa derrame pleural ni neumotórax. Grandes vasos mediastínicos de calibre normal. Corazón de tamaño normal. Linfonodos mediastínicos de tamaño normal.

IMPRESIÓN:
Imágenes quísticas pulmonares bilaterales, sin cambios respecto a examen previo.